Informe de TC de tórax

Descripción de hallazgos:
Árbol traqueo-bronquial principal permeable. Discreto engrosamiento bronquial de los lóbulos inferiores. No se observa focos de condensación. Densidades nodulares centrolobulillares periféricas en los lóbulos superiores, posiblemente en relación con hábito tabáquico, sin cambios. Atelectasias subsegmentarias en língula y bibasales. Nódulos pulmonares bilaterales menores de 4 mm sin cambios, no se observan nuevos nódulos. Tenue opacidad en vidrio esmerilado en la periferia del segmento superior del lóbulo inferior derecho, confluente, que ha aumentado de densidad. No se observa derrame pleural ni neumotórax. Corazón de tamaño normal, pericardio fino. Vasos mediastínicos de calibre normal, con placas de ateroma calcificadas parietales aórticas. Linfonodos mediastínicos de tamaño normal.

Impresión diagnóstica:
Opacidad en vidrio esmerilado persistente en el lóbulo inferior derecho, de mayor densidad que en examen previo. Pequeños nódulos pulmonares bilaterales de naturaleza indeterminada, sin cambios. Ateromatosis cálcica aórtica.